TC de tórax

Hallazgos:
Examen con artefacto de movimiento respiratorio. Se logra adecuado contraste a nivel de arteria pulmonar y ramas segmentarias. No se observan defectos de llene sugerentes de trombos. Dilatación el tronco de la arteria pulmonar, mide 32 mm. Resto de vasos supraaórticos sin cambios. Trombo parcialmente oclusivo en vena yugular derecha, de menor tamaño. Corazón aumentado de tamaño, sin desviación de septo y con relación VD/VI menor a 1. Válvulas protésicas mitral y aórtica. Traquea y bronquios principales permeables. Traqueostomía con extremo distal a 49 mm de la carina. Opacidades parcheadas en vidrio esmerilado bilaterales sin cambios significativos. Atelectasia del lóbulo inferior izquierdo y parcial del inferior derecho. Moderado derrame pleural bilateral, mayor a derecha, de leve mayor cuantía que en examen previo. Ya no se observa el pig tail de drenaje pleural izquierdo. No se observa linfonodos mediastínicos aumentados de tamaño. Catéteres venosos centrales subclavio derecho y yugular izquierdo con sus extremos distales en vena cava superior e insinuado en cayado de la vena azigos respectivamente. Sonda enteral avanzada a abdomen.

Impresión:
Examen sin evidencias de tromboembolismo pulmonar. Atelectasia lobar inferior izquierda y parcial del lóbulo inferior derecho. Moderado derrame pleural bilateral. Resto sin cambios significativos.